TC de tórax

Hallazgos:
Tráquea y bronquios principales permeables. Campos pulmonares sin imágenes de condensación ni nódulos mayores a 4 mm. Como variante anatómica existe un origen común del tronco braquio cefálico y la arteria carótida izquierda. Ateromatosis cálcica coronaria. Aumento de calibre del tronco de la arteria pulmonar, mide 33 mm. No se observan linfonodos hiliares o mediastínicos aumentados de tamaño. Leve enfisema paraseptal aislado apical izquierdo. Derrame pericárdico moderado, con bolsillo de hasta 16 mm. No se observa derrame pleural ni neumotórax. Corazón aumentado de tamaño a expensas del VI. Esqueleto torácico sin lesiones traumáticas ni infiltrativas evidentes.

Impresión:
Sin hallazgos sugerentes de edema pulmonar. Cardiomegalia. Aumento de calibre del tronco de la arteria pulmonar. Moderado derrame pericárdico. Leve enfisema pulmonar.